Descripción de hallazgos: Árbol tráqueo bronquial principal permeable. No se observa focos de condensación. Enfisema paraseptal y centrolobulillar moderado, de predominio en lóbulos superiores. Opacidades reticulares de predominio en segmento lateral del lóbulo medio y segmentos basales posteriores de los lóbulos inferiores, asociado a algunas bronquiectasias por tracción. No se observa panalización. No se observa nódulos pulmonares de carácter sospechoso. Pequeños nódulos pulmonares calcificados derechos menores de 3 mm, benignos. Discreto engrosamiento pleural apical bilateral. No se observa derrame pleural ni pericárdico. Corazón de tamaño conservado. Grandes vasos mediastínicos de trayecto y calibre conservados. No se observa linfonodos mediastínicos mayores de 10 mm. Calcificaciones parietales aórticas y en arterias coronarias derecha y descendente anterior. Pequeña hernia hiatal por deslizamiento. Esqueleto torácico sin lesiones traumáticas ni infiltrativas evidentes. Espondilosis dorsal.
Impresión: Examen sin evidencias de diseminación torácica de primario conocido. Enfisema asociado a fibrosis pulmonar. Ateromatosis aortocoronaria. Pequeña hernia hiatal.